HALLAZGOS: Tráquea y bronquios fuentes permeables. En la región central del segmento superior del lóbulo inferior derecho se identifica una masa de contornos lobulados, parcialmente definidos, que mide aproximadamente 34 x 22 mm, que compromete los bronquios subsegmentarios y se asocia a bandas parenquimatosas densas e imágenes nodulares satélite de relleno alveolar. Pequeño foco de condensación periférico de relleno alveolar basal posterior derecho. Algunos nódulos pulmonares bilaterales de hasta 5 mm. Imágenes quísticas de 8 mm en el segmento apicoposterior del lóbulo superior izquierdo. No se observa derrame pleural ni neumotórax. Grandes vasos mediastínicos de calibre conservado. Corazón levemente aumentado de tamaño. Leve derrame pericárdico. Linfonodos supraclaviculares izquierdos, paratraqueales bilaterales superiores e inferiores, subcarinales y prevasculares aumentados de tamaño hasta 13 mm, estos últimos agrupados.
IMPRESIÓN: Masa pulmonar del lóbulo inferior derecho, de aspecto neoplásico. Nódulos pulmonares bilaterales de naturaleza indeterminada. Adenopatías supraclaviculares izquierdas y mediastínicas. Pequeño foco de relleno alveolar basal derecho. Cardiomegalia y leve derrame pericárdico.